TOMOGRAFÍA COMPUTADA DE TÓRAX

DESCRIPCIÓN DE HALLAZGOS:
Tráquea y bronquios principales permeables, con mucosidades en tráquea. En el parénquima pulmonar no se observan focos de condensación ni nódulos pulmonares. No se observa derrame pleural. Clips quirúrgicos de revascularización coronaria. Grandes vasos mediastínicos de calibre conservado. Ateromatosis calcificada de coronarias, arco aórtico y origen de los vasos supraaórticos. Corazón de tamaño normal, no se observa derrame pericárdico. Linfonodos mediastínicos de tamaño conservado. No se observa lesiones óseas traumáticas ni destructivas. Alambres de esternotomía continuos.

IMPRESIÓN DIAGNÓSTICA:
Examen sin hallazgos de diseminación torácica. Ateromatosis aortocoronaria.